Tomografía computada de tórax
Hallazgos: Tráquea y bronquios principales permeables. Moderada cantidad secreciones en bronquio izquierdo. Cánula de traqueostomía bien posicionada. Sonda enteral por esófago torácico con extremo distal dirigido abdomen. Pulmones poco insuflados, opacidades reticulares gruesas, área de aumento de la densidad vidrio esmerilado, bronquiectasias por tracción y algunas imágenes quísticas de paredes finas hacia las bases, que no presentan cambios significativos al comparar con tomografía del día 24 de diciembre disponible. Corazón aumentado de tamaño, secuela de infarto antero septal apical. No observo neumomediastino. Vía venosa izquierda con extremo distal en vena cava superior. Calcificación leve de la aorta torácica. Voluminosa hernia hiatal. No observo derrame pleural ni pericárdico significativos. Aplastamiento vertebral de la cava vértebra dorsal y primera lumbar, sin cambios.
Impresión: Alteración pulmonar difusa con elementos de fibrosis, que no presenta cambios significativos el comparar con estudio precedente. Hernia hiatal. Fracturas flexocompresivas dorsales no recientes. Resto sin cambios.